Tomografía computada de tórax
Hallazgos: Ascenso del hemidiafragma derecho. Árbol tráqueo-bronquial principal permeable. Bronquiectasias cilíndricas en el lóbulo medio. No se observa focos de condensación. Nódulo pulmonar calcificado en el segmento superior del lóbulo inferior izquierdo de 3 mm, benigno. No se observa nódulos pulmonares sospechosos. Leve engrosamiento septal pulmonar bilateral, algo mayor a derecha. Derrame pleural laminar bilateral. Aurícula izquierda aumentada de tamaño, mide hasta 38 mm2. Algunas calcificaciones en la arteria coronaria izquierda. Leve aumento de grosor de las paredes del VI. Válvula aórtica con tres velos, presenta extensas calcificaciones. Calcificaciones del anillo mitral. Aorta de calibre conservado. Presenta algunas calcificaciones parietales en el aspecto inferior del arco aórtico, en la emergencia de sus ramas principales y en la porción descendente. No se observa calcificaciones de la aorta ascendente. Arteria pulmonar permeable, mide 28 mm. No se observa linfonodos mediastínicos mayores a 10 mm de diámetro menor. No se observa lesiones traumáticas ni destructivas evidentes. Pequeñas calcificaciones en la región mamaria derecha, inespecíficas. Moderada dilatación de la vía biliar intra y extrahepática, alcanza 11 mm en el colédoco. Quistes renales derechos.
Impresión: Signos de valvulopatía aórtica. Cardiomegalia, con dilatación auricular izquierda y leve hipertrofia ventricular izquierda. Signos de edema intersticial pulmonar. Derrame pleural laminar bilateral. Ateromatosis aórtica, coronaria y de troncos supraaórticos. Dilatación de vía biliar intra y extrahepática.